Tomografía computada de tórax
Hallazgos: Examen técnicamente adecuado, con buena opacificación de la arteria pulmonar y sus ramas. No se observan defectos de llene sugerentes de trombos. Tronco de la arteria pulmonar de 25 mm de diámetro. Cámaras cardiacas aumentadas de tamaño, de mayor magnitud que estudio previo, con dilatación de ambas aurículas. Se mantiene relación normal VD/VI < 1. Importante derrame pleural bilateral, con atelectasia pasiva del lóbulo inferior derecho y de la mayor parte del lóbulo inferior izquierdo. Aorta permeable, de calibre normal, con calcificaciones parietales. No se observa derrame pericárdico. No se observan linfonodos mediastínicos ni hiliares aumentados de tamaño. Esqueleto torácico sin lesiones traumáticas ni destructivas.
Impresión diagnóstica: Examen sin evidencia de tromboembolismo pulmonar. Cardiomegalia. Derrame pleural bilateral con atelectasia pasiva de lóbulos inferiores.